TOMOGRAFÍA COMPUTADA DE TÓRAX

DESCRIPCIÓN DE HALLAZGOS:
Árbol tráqueo-bronquial principal permeable. Grandes vasos mediastínicos de trayecto y calibre normal. Pulmones bien insuflados, sin imágenes de condensación. Nódulo de 3 mm en segmento apical del LSD, de reciente aparición. Nódulo descrito en examen previo ha desaparecido. No se observa derrame pleural. Adenopatía paraortica izquierda de 9 mm, antes de 18 mm. presenta transformación adiposa. Adenopatía retrocrural derecha mide 22 mm, antes 20 mm. Corazón de tamaño normal.

IMPRESIÓN DIAGNÓSTICA:
Adenopatía mediastinica de menor tamaño que en examen previo. Adenopatía retrocrural estable.